TC de tórax

Hallazgos:
Examen técnicamente adecuado, con buena opacificación de la arteria pulmonar y sus ramas. Imágenes sugerentes de artefacto de movimiento a nivel de la porción ascendente del tronco de la arteria pulmonar. No se observa defectos de llene en el árbol arterial pulmonar compatibles con trombos. Tronco de la arteria pulmonar de 21 mm de diámetro. Destaca dilatación inespecífica de la porción proximal de las arteria pulmonares justo distal a su origen, algo mayor a derecha. Cámaras cardiacas de tamaño conservado, con relación VD/VI < 1. Grandes vasos mediastínicos con disposición normal. Ateromatosis parietal calcica aortica y del origen de los vasos supraaorticos. Como variante anatómica se aprecia un origen bovino de la arteria carótida interna izquierda. No se observan linfonodos mediastínicos aumentados de tamaño. Superficies pleurales y pericardio sin alteraciones. Árbol traqueo-bronquial principal permeable. Pulmones adecuadamente insuflados, sin imágenes de condensación ni nódulos. Pequeña atelectasia subsegmentaria en el aspecto basal de la lingula.

Impresión:
Examen sin evidencias de tromboembolismo pulmonar. Ateromatosis parietal calcica aortica y del origen de los vasos supraaorticos. Pequeña atelectasia subsegmentaria en el aspecto basal de la lingula.